TOMOGRAFÍA COMPUTADA DE TÓRAX
HALLAZGOS: Árbol tráqueo-bronquial principal permeable. Grandes vasos mediastínicos de trayecto y calibre normal. Condensación del lóbulo inferior izquierdo que realza con uso de contraste, asociado a moderada cantidad de derrame pleural de densidad cercana al agua sin tabicaciones. Pleura circundante no muestra realce patológico. Banda atelectásica de lóbulo inferior derecho. No se observa linfonodos mediastínicos aumentados de tamaño. Corazón de tamaño normal. Colecciones abdominales subfrénicas algunas de ellas con gas en su interior.
IMPRESIÓN: Condensación de lóbulo inferior izquierdo. Derrame pleural izquierdo. Atelectasia subsegmentaria del lóbulo inferior derecho. Colecciones abdominales subfrénicas